Informe de TC de tórax

Antecedentes clínicos:
Compromiso de conciencia estudio. Obs sepsis severa sin foco con disfunción del sistema nervioso central.

Descripción de hallazgos:
Pulmones hipoinsuflados. Pequeños focos de vidrio esmerilado y de condensación en los segmentos basales posteriores bilaterales. Atelectasias subsegmentarias en ambas bases. Superficies pleurales y pericárdicas sin alteraciones Grandes vasos mediastínicos de calibre normal Corazón aumentado de tamaño a expensas de crecimiento es de aurículas en forma bilateral. No se identifican linfonodos mediastínicos aumentado de tamaño. No se identifican lesiones óseas de aspecto agresivo.

Impresión:
Pequeños focos de vía esmerilado de condensación en ambas bases que por este contexto de forma inflamatoria infecciosa, con patrón atípico de COVID. Cardiomegalia.